Tomografía computada de tórax

Descripción de hallazgos:
Tráquea y bronquios principales permeables. Parénquima pulmonar sin condensaciones ni nódulos pulmonares. No hay presencia de derrame pleural. Linfonodos mediastínicos de tamaño y aspecto normal. Grandes vasos mediastínicos de calibre y trayecto conservado. Lesiones degenerativas de la columna dorsal.

Impresión:
Estudio sin evidencia de diseminación intratorácica.